TC de tórax

Hallazgos:
Via venosa yugular derecha con extremo distal en vena cava superior. Árbol tráqueobronquial principal permeable. Grandes vasos mediastínicos de trayecto y calibre normales. Calcificaciones parietales aórticas. Extensa condensación en lóbulos superior derecho y lóbulo medio. Enfisema paraseptal superior izquierdo. Foco de ocupación del espacio aéreo en el segmento apicoposterior del Lóbulo superior izquierdo con imagen quística en su interior del 16 mm Leve derrame pleural derecho. Adenopatías paratraqueales derechas de hasta 12 mm de leve mayor tamaño que en estudio previo. Corazón de tamaño normal. Colelitiasis calcica.

Impresión diagnóstica:
Extensa condensación del lóbulo superior derecho y lóbulo medio. Cambios de aspecto cicatricial en el lóbulo superior izquierdo posiblemente secundario a radioterapia. Enfisema pulmonar. Leve derrame pleural derecho Ateromatosis calcica de aorta.